Hallazgos:
Vía aérea central permeable. Discreto engrosamiento de las paredes bronquiales, menor que en estudio previo. Resolución prácticamente completa de los focos de condensación y de vidrio esmerilado, así como de los nódulos centrolobulillares visibles previamente, solo persisten dos focos pequeños y tenues peribroncovasculares de densidad en vidrio esmerilado en segmento basal posterior derecho, de aspecto residual. No se observa nódulos sospechosos. Superficies pleurales y pericardio sin alteraciones. Corazón de tamaño normal. Grandes vasos mediastínicos de trayecto y calibre normal. No se observa adenopatías mediastínicas. Esqueleto torácico sin lesiones de aspecto agresivo.

Impresión:
Resolución prácticamente completa de la neumonía multifocal descrita previamente, persistiendo tenue opacidad basal posterior derecha de aspecto residual.